TC de tórax

Hallazgos:
Árbol tráqueo-bronquial principal permeable. Pulmones bien insuflados, sin imágenes de condensación ni nódulos. No se observa derrame pleural. Grandes vasos mediastínicos de trayecto y calibre normal. Calcificaciones parietales del arco aórtico y de coronaria izquierda. No se observa linfonodos mediastínicos aumentados de tamaño. Corazón de tamaño normal.

Impresión:
Examen sin signos sugerentes de diseminación torácica macroscópica de su patología de base. Ateromatosis cálcica aórtica y coronaria izquierda.